Tomografía computada de tórax
Hallazgos: Tubo traqueal bien posicionado. Traquea y vía aérea central permeables. Pulmones poco insuflados, extensas atelectasias basales de ambos lóbulos inferiores. Moderado derrame pleural bilateral, no se demuestra realce de las hojas pleurales, el espesor de derrame aproximado es de 2.7 cm a derecha y 2.4 cm a izquierda. La arteria pulmonar es d e calibre normal, con extensa calcificación ateromatosa del arco y segmento descendente. Corazón aumentado de tamaño con aumento del calibre de la aurícula izquierda. Sonda enteral por esófago torácico, con extremo distal dirigido al abdomen. Abundante linfonodos en ambas regiones axilares con los caracteres de adenopatías.
Impresión diagnóstica: Extensas atelectasias bibasales. Derrame pleural bilateral. Adenopatías axilares. Ateromatosis aórtica.